INFORME DE TC DE TÓRAX

DESCRIPCIÓN DE HALLAZGOS:
En el territorio vascular pulmonar no se observan defectos de llene que sugieran tromboembolismo. El tronco de la arteria pulmonar es de calibre normal, mide 27 y 26 mm. Corazón aumentado de tamaño a expensas de cavidades izquierdas. Aorta torácica de trayecto y calibre normal, con placas de ateroma calcificada en cayado y aorta descendente. Linfonodos mediastínicos levemente aumentados de tamaño. Tráquea y bronquios permeables. Tubo traqueal bien situado. Moderado derrame pleural bilateral, algo mayor a derecha, asociado a atelectasia y condensación de lóbulos inferiores. Además se observa condensación de distribución central que compromete los lóbulos superiores y en LM, con respecto de la periferia. En el hemitórax izquierdo se observa una imagen aérea periférica que corresponde a una bula o un neumotórax tabicado. No se identifican lesiones óseas.

IMPRESIÓN DIAGNÓSTICA:
Examen sin hallazgos sugerentes de tromboembolismo pulmonar. Cardiomegalia. Moderado derrame pleural bilateral, simétrico. Atelectasia en ambos lóbulos inferiores asociado al derrame. Focos de condensación perihiliar que plantean el diagnóstico diferencial una insuficiencia cardíaca y un distress respiratorio.